Informe de TC de tórax
Hallazgos: En el parénquima pulmonar se observan múltiples pequeños nódulos, la mayoría de ellos de ubicación peribroncovascular o centrolobulillar. Se observa un pequeño foco de condensación en el lóbulo superior izquierdo, con una pequeña imagen aérea en su interior. Las paredes bronquiales se aprecian levemente engrosadas. Bandas lineales de aspecto atelectásico basal izquierdo. No se observa derrame. Grandes vasos de configuración y calibre conservado. Linfonodos mediastínicos de tamaño normal. Corazón sin alteraciones.
Impresión diagnóstica: Múltiples pequeños nódulos pulmonares distribuidos difusamente de aspecto no específico, que podrían corresponder a un compromiso infeccioso de la vía aérea distal.